Tomografía computada de tórax

Descripción de hallazgos:
Tráquea y bronquios principales permeables. Traqueocele posterolateral derecho. Secreciones en el lumen de la tráquea. Nódulo sólido de márgenes espiculados del segmento apicoposterior de lóbulo superior izquierdo de aproximadamente 20 mm, que determina retracción del parénquima adyacente, estable. Nódulo subpleural adyacente a la cisura mayor izquierda en el segmento apicoposterior de 13 mm, que tampoco ha variado. Nódulos calcificados bilaterales, benignos. Extensa panalización de predominio periférico y basal, asociada a bronquiectasias y bronquiolectasias por tracción, sin cambios significativos con respecto a estudio anterior. Enfisema paraseptalsustancial bilateral. Ha disminuido de tamaño y densidad el foco de relleno alveolar del segmento basal posterior del lóbulo inferior izquierdo y también el contenido líquido en el lumen de la cavidad aérea del mismo lóbulo. Pleura y pericardio sin alteraciones. Corazón aumentado de tamaño, por dilatación de las cavidades derechas. Reemplazo adiposo subendocárdico y calcificaciones en la pared septal del VI, con extensión apical. Grandes vasos mediastínicos de calibre normal. Ateromatosis calcificada de aorta y coronarias. Adenopatía paratraqueal baja derecha, sin cambios, con calcificación central. No se observan lesiones óseas traumáticas ni destructivas. Cambios degenerativos cervicales bajos.

Impresión:
Enfermedad pulmonar difusa avanzada, con patrón compatible con neumonía intersticial usual (UIP), estable y enfisema pulmonar Nódulos pulmonares de lóbulo superior izquierdo, uno de ellos de morfología sospechosa, estables en tamaño. Disminución significativa del foco de condensación de los signos inflamatorios intraquísticos basales izquierdos. Ateromatosis aortocoronaria. Secuela de infarto septal y apical del VI. Cardiomegalia, con dilatación de cámaras derechas.